Informe de TC de tórax
Hallazgos: Árbol traqueo-bronquial principal permeable. Nódulo solido de 3 mm en el segmento basal lateral del lóbulo inferior derecho (imagen 83). No se observa imágenes imágenes de condensación. Superficies pleurales y pericardio sin alteraciones. Corazón de tamaño normal. Grandes vasos mediastínicos de trayecto y calibre normales. No se observan linfonodos mediastínicos aumentados de tamaño. No se observa adenopatías axilares. Esqueleto torácico sin lesiones traumáticas ni infiltrativas evidentes.
Impresión diagnóstica: Pequeño nódulo pulmonar derecho de naturaleza indeterminada.